Informe de TC de tórax
Hallazgos: Arbol traqueobronquial principal permeable. En el parénquima pulmonar no se demuestran nódulos ni masas, tampoco hay signos de enfermedad pulmonar intersticial. No se observa derrame pleural. La aorta y la arteria pulmonar es de calibre y trayecto normal. No hay adenopatías mediastínicas. Corazón de tamaño normal. No hay alteraciones pericárdicas.
Impresión diagnóstica: Sin hallazgos de significado patológico.